Tomografía computada de tórax

Descripción de hallazgos:
Estudio con abundante artefacto de movimiento respiratorio y cardiaco, en estas condiciones: Árbol traqueo bronquial principal permeable. Pulmones hipoinsuflados. Persisten focos de condensación del segmento lateral de LM y segmento superior del LID, de similar cuantía respecto a estudio previo. Han aparecido nuevos focos de condensación en segmentos basales del LID, predominantemente periféricos, asociado a broncogramas aéreos e imágenes en vidrio esmerilado. Condensación y atelectasia parcial del lóbulo inferior izquierdo, sin cambios significativos. Los nódulos pulmonares del lóbulo superior izquierdo, previamente descritos, han aumentado ligeramente de tamaño, actualmente miden 7 y 6 mm, previamente median 6 y 4 mm (IMG 30 y 46 respectivamente). El nódulo pulmonar del LID de 6 mm también ha aumentado de tamaño, actualmente mide 8 mm (Img 81). El resto de lesiones del parénquima pulmonar se han mantenido sin variación significativa. Leve derrame pleural bilateral, sin cambios. Escaso neumotórax derecho. Pericardio sin alteraciones. Sonda enteral con extremo inferior avanzado hacia abdomen. Signos de trombo embolismo pulmonar bilateral, destacando que el trombo de la arteria pulmonar derecha ha aumentado discretamente de tamaño ¿trombo tumoral?. Persiste gran aumento de volumen de partes blandas en la región retropectoral infraclavicular derecha, sin variaciones significativas. Resto de estudios sin cambios.

Impresión:
Aumento de tamaño de lesiones nodulares sugerentes de metástasis. Aparición de focos de condensación en segmentos basales del LID asociado a imágenes de broncograma aéreo lo que sugiere un origen infeccioso y no infartos. Imagen de trombo de la arteria pulmonar derecha ha aumentado de tamaño. ¿trombo tumoral? Neumotórax derecho de menor cuantía respecto a estudio previo. Resto de estudios sin cambios significativos.